TOMOGRAFÍA COMPUTADA DE TÓRAX

HALLAZGOS:
Vía aérea principal permeable. Mínima dilatación bronquial bibasal. Leve retículo periférico en lóbulos inferiores. No se identifica áreas de condensación ni nódulos pulmonares de aspecto sospechoso. No hay evidencias de derrame pleural ni pericárdico. Corazón de tamaño conservado. Arteria pulmonar de calibre conservado. Aorta de calibre normal, con placas de ateroma calcificadas. No se identifica adenopatías mediastínicas ni axilares. Ascenso de la unión esofagogástrica con caracteres de hernia. Cambios degenerativos dorsolumbares. Fijación posterior transpedicular dorsolumbar. No se observa lesiones óseas destructivas.

IMPRESIÓN DIAGNÓSTICA:
Leve retículo periférico bibasal , sugerente de enfermedad pulmonar difusa inicial. Escasas bronquiectasias bibasales. Hernia del hiato por deslizamiento. Ateromatosis aórtica.